TOMOGRAFÍA COMPUTADA DE TÓRAX

DESCRIPCIÓN DE HALLAZGOS:
Cambios postquirúrgicos de segmentectomía posterior del lóbulo superior derecho con material de sutura metálica. Tubo pleural en hemitorax derecho transcurriendo por cisura mayor con extremo distal adyacente al hilio ipsilateral, con foco de condensación y atelectasia a este nivel, que impresiona en contexto postquirúrgico. Resto de arbol traqueo-bronquial principal permeable. Bandas atelectásicas subsegmentarias bilaterales. Opacidad en vidrio esmerilado en segmento anterior del lóbulo superior izquierdo y língula, de aspecto indeterminado. No se observan nódulos sospechosos. Leve neumotórax derecho asociado a enfisema de partes blandas del hemitorax ipsilateral. Pericardio sin alteraciones. Corazón de tamaño normal. Grandes vasos mediastínicos de trayecto y calibre normales. La arteria pulmonar mide 27 mm. Ateromatosis cálcica aórtica. Reservorio de quimioterapia en hemitorax derecho con extremo distal en vena cava superior. No se observan linfonodos mediastínicos aumentados de tamaño. Adenopatías cervicales izquierdas de hasta 10 mm y axilares bilaterales de 18 mm. Cambios degenerativos de columna dorsal.

IMPRESIÓN:
Cambios postquirúrgicos de segmentectomía posterior del lóbulo superior derecho. Leve neumotórax derecho asociado a enfisema de partes blandas ipsilateral. Foco de vidrio esmerilado del lóbulo superior izquierdo de aspecto indeterminado. Atelectasias subsegmentarias bilaterales. Ateromatosis aórtica. Adenopatías axilares bilaterales y cervicales.